Tomografía computada de tórax
Hallazgos: Árbol traqueo bronquial principal permeable. Engrosamiento difuso de las paredes bronquiales. Han aparecido múltiples imágenes nodulares rodeadas de vidrio esmerilado en el segmento posterior del LSD, de hasta 14 mm. Las ubicadas en la periferia tienden a retraer la pleura visceral. Persisten las bandas atelectásicas de la língula y LID. Corazón de tamaño normal. Pericardio sin alteraciones. Grandes vasos mediastínicos de calibre y trayecto normales. Placas de ateroma de superficie irregular en el arco aórtico, aorta descendente y en vasos supraaórticos, de superficie irregular y gruesas, sin cambios significativos. Las adenopatías subclavia izquierda y cervical inferior izquierda, no han variado significativamente de tamaño, miden 12 y 9 mm respectivamente. No se observan lesiones óseas destructivas o infiltrativas.
Impresión diagnóstica: Las opacidades nodulares visibles en el lóbulo superior derecho impresionan ser de origen inflamatorio-infeccioso. Adenopatías mediastínica sin cambios. Ateromatosis aórtica con las características descritas.